Hallazgos:
Examen limitado por artefacto de movimiento respiratorio. Árbol tráqueo-bronquial principal permeable. Grandes vasos mediastínicos de trayecto y calibre normal. Calcificaciones parietales aorticas y de troncos supraaórticos. No se observa linfonodos mediastínicos aumentados de tamaño. Aumento significativo del compromiso pulmonar bilateral, actualmente corresponde casi exclusivamente a focos de condensación parcheados, tanto peribroncovasculares como periféricos, mayores en las regiones medias y basales, con escaso vidrio esmerilado, que se asocian a bronquiectasias y bronquioloectasias; leve disminución de volumen de los lóbulos inferiores. Derrame pleural bilateral leve. No se observa neumotórax. Corazón de tamaño normal. Calcificaciones coronarias y de los velos de la válvula aórtica. No se observa derrame pericárdico. Catéter venoso central periférico derecho con extremo distal en vena cava superior. Cambios degenerativos de columna dorsal y cervical, no se observan lesiones óseas de carácter agresivo. Cálculos calcificados en el seno renal derecho. Nódulos hipodensos en el riñón izquierdo, de aspecto quístico.

Impresión:
Extensa neumonía multifocal bilateral, con las características descritas, con algunos signos de organización. Aparición de leve derrame pleural bilateral. Ateromatosis aortocoronaria.